Tomografía computada de tórax
Descripción de hallazgos: Árbol traqueo-bronquial principal permeable. Leve engrosamiento bronquial. Opacidades parcheadas en vidrio esmerilado bilaterales, de predominio en lóbulo superior derecho, con algunos nodulillos en vidrio esmerilado con distribución en árbol en brote, también se observa algunos pequeños focos más condensantes de predominio en el segmento anterior del lóbulo superior y en el segmento basal medial del lóbulo inferior derechos. Superficies pleurales y pericardio sin alteraciones. Corazón de tamaño normal. Grandes vasos mediastínicos de trayecto normal. Aumento calibre de la arteria pulmonar, mide 34 mm así como también de sus ramas reflejando hipertensión pulmonar. No se observan linfonodos mediastínicos aumentados de tamaño. Esqueleto torácico sin lesiones.
Impresión: Opacidad parcheada y media del lado bilaterales asociado a algunos nodulillos contusiones árbol en brote y algunos pequeños focos de condensación, sugerente de proceso inflamatorio en evolución. Signos de hipertensión pulmonar.